TC de tórax

Hallazgos:
Cánula de traqueostomía bien posicionada. Tráquea y bronquios principales permeables. Respecto a control previo ha aumentado el derrame pleural bilateral, de modo que en la actualidad es moderado a severo y determina atelectasia pasiva de ambos lóbulos inferiores. En el resto del parénquima pulmonar se reconoce compromiso difuso caracterizado por pequeños focos de aumento de la densidad en vidrio esmerilado centrolobulillares y engrosamiento difuso de los septos interlobulillares, compatibles con edema pulmonar. En el mediastino se observa múltiples linfonodos, de ubicación paratraqueal inferior, en ventana aortopulmonar y subcarinales, menores de 10 mm de diámetro menor. Aorta y arteria pulmonar de calibre normal, de adecuada permeabilidad de ramas de la arteria pulmonar hasta el nivel segmentario. Corazón globalmente aumentado de tamaño. No observo alteraciones pericárdicas, y hay un derrame pericárdico laminar anterior de unos 6 mm de espesor. Sonda enteral por esófago torácico con extremo distal dirigido hacia el abdomen. No observo neumotórax.

Impresión diagnóstica:
Control de infarto del miocardio extenso, se encuentra un aumento significativo del derrame pleural respecto a control previo. Signos de edema pulmonar. Cardiomegalia.